Informe de TC de tórax
Hallazgos: Se logra adecuada opacificación de la arteria pulmonar, la cual es de calibre normal. Se observan defectos de llene parciales del lumen en rama interlobar derecha extendiendose hacia ramas segmentarias basales y del segmento superior del lobulo inferior. A izquierda se observa también defecto de llene que ocupan parcialmente el lumen en las arterias pulmonares de los segmentos anterior y ápico posterior del lóbulo superior y en el origen de la arteria de la língula y de las arterias basales del lóbulo inferior. En el parénquima no se observan focos de condensación. Los vasos mediastínicos principales de configuración habitual. No se observan adenopatías mediastínicas. Corazón de tamaño normal, sin evidencias de sobrecarga de crecimiento del ventrículo derecho, así como tampoco hay signos de derrame pericárdico. No hay evidencias de derrame pleural.
Impresión: Signos de tromboembolismo pulmonar agudo, a nivel segmentario y subsegmentario según lo descrito. No hay signos de sobrecarga ventricular derecha.